INFORME DE TC DE TÓRAX
DESCRIPCIÓN DE HALLAZGOS: Vía aérea principal permeable. Tubo traqueal en posición baja, a 11 mm de la carina. Atelectasia de gran parte de los lóbulos inferiores y atelectasia del segmento lingular inferior. Derrame pleural bilateral leve, con densidad de agua. No se identifica neumotórax. Glándula tiroides aumentada de tamaño, forma difusa. Grandes vasos mediastínicos permeables. Dilatación del tronco arteria pulmonar, mide 36 mm. Corazón de tamaño conservado. No se observa derrame pericárdico. Dos sondas enteral es avanzadas a abdomen. No se identificaron adenopatías según criterio de tamaño. Catéter central derecho con extremo distal en vena cava superior. Sin lesiones óseas de carácter agresivo.
IMPRESIÓN: Derrame pleural bilateral leve. Atelectasias bibasales. Dilatación de la arteria pulmonar. Tubo traqueal en posición baja. Bocio difuso.